Tomografía computada de tórax

Hallazgos:
Tráquea y bronquios permeables, de calibre normal. Secuelas actínicas en las regiones mediales de ambos pulmones, sin variaciones. No se observa derrame ni engrosamientos pleurales. Grandes vasos de configuración y calibre conservado. Corazón de tamaño normal. Discreta cantidad de líquido pericárdico. Linfonodos mediastínicos e hiliares normales. Cambios quirúrgicos en el mediastino ántero-superior. Por delante de la aorta y la arteria pulmonar persiste una lesión de partes blandas sin cambios de morfología ni tamaño al comparar con estudio anterior del 11 de Abril del 2012. No han aparecido otras alteraciones. Estructura ósea de aspecto conservado.

Impresión:
Timoma operado. Remanente post operatorio en mediastino anterior sin cambios al comparar con estudio previo. Secuelas actínicas en ambos pulmones. Discreta cantidad de líquido pericárdico.